TOMOGRAFÍA COMPUTADA DE TÓRAX

DESCRIPCIÓN DE HALLAZGOS:
Árbol traqueo-bronquial principal permeable. Atelectasia subsegmentarias bibasales mayor a derecha, el nódulo descrito en estudio previo en base pulmonar derecha presumiblemente en el espesor del pulmón colapsado, no es visible en este estudio. No se observa focos de condensación. Leve derrame pleural derecho. Pericardio fino. Corazón de tamaño normal. Ateromatosis parcialmente calcificada aortica, en el origen de los vasos supraaórticos y coronarias. Se identifica linfonodo paracardíaco derecho que actualmente mide 10 mm. en su eje corto, en el que medía 4 mm en estudio previo. No se observan otros linfonodos mediastínicos mayores de 10 mm. Esqueleto torácico sin lesiones traumáticas ni infiltrativas. Reservorio de quimioterapia sobreproyectados en la superficie del músculo pectoral mayor derecho con extremo distal de catéter en vena cava superior. Moderada a severa ascitis Pequeña hernia hiatal por deslizamiento.

IMPRESIÓN:
Aumento de tamaño de linfonodo paracardíaco derecho. Leve derrame pleural derecho Moderada a severa ascitis. Atelectasias bibasales Ateromatosis aorto-coronaria